TC de tórax

Descripción de hallazgos:
Árbol traqueo-bronquial principal permeable. Pulmones adecuadamente insuflados, sin imágenes de condensación ni nódulos mayores de 3 mm, sin imágenes sugerentes de focos contusos pulmonares. Bandas atelectásicas bibasales. No se observa derrame pleural ni neumotorax. Superficies pleurales y pericardio sin alteraciones. Corazón de tamaño normal. Grandes vasos mediastínicos de trayecto y calibre normales. Ateromatosis aortocoronaria. Linfonodo de 9 mm paratraqueal, no se observan linfonodos mediastínicos mayores de 10 mm. Esqueleto torácico sin lesiones, en particular no se evidencian fracturas costales en estudio en ventana ósea. En cortes abdominales se observan glándulas suprarrenales aumentadas de tamaño de aspecto nodular con gruesa calcificación a derecha de 10 mm.

Impresión diagnóstica:
Examen sin evidencia de fractura ni complicación traumatica pulmonar. Bandas atelectasicas bibasales. Ateromatosis aortocoronaria. Engrosamiento bilateral de glandulas suprarrenales